Tomografía computada de tórax

Hallazgos:
Vía aérea principal permeable. Secreciones en el lumen de la tráquea. No se observa imágenes de condensación ni nódulos sospechosos. Algunas atelectasias segmentarias bibasales. Ascenso de la cúpula frénica izquierda. Superficies pleurales sin alteraciones. Líquido laminar pleural izquierdo. Corazón de tamaño normal. Leve derrame pericárdico. Ateromatosis coronaria. Calcificación del anillo mitral. Grandes vasos mediastínicos de trayecto y calibre normales, con ateromatosis aórtica y de vasos supraaórticos. Pequeñas adenopatías paracardíacas bilaterales de hasta 6 mm. No se identifica lesiones óseas traumáticas ni destructivas. Calcificaciones perihumerales bilaterales.

Impresión:
Pequeñas adenopatías paracardíacas. Leve derrame pericárdico y derrame laminar pleural izquierdo. Atelectasias bibasales. Ateromatosis aortocoronaria y vasos supraaórticos.